TC de tórax

Hallazgos:
Se logra adecuado contraste a nivel de arteria pulmonar y ramas segmentarias. No se observan defectos de llene sugerentes de trombos. Arteria pulmonar a nivel de la bifurcación de calibre normal. Cámaras cardiacas de tamaño normal, sin desviación de septo y con relación VD/VI menor a 1. Aorta de trayecto y calibre normal. Árbol tráqueo-bronquial principal permeable. Bandas atelectásicas subsegmentarias bibasales mayores a derecha. No se observan condensaciones ni nódulos sospechosos. No se observa derrame pleural. No se observa linfonodos mediastínicos aumentados de tamaño. Linfonodos hiliares derechos levemente aumentados de tamaño hasta 6 mm.

Impresión:
Examen sin evidencias de tromboembolismo pulmonar. Bandas atelectásicas bibasales.